Hallazgos:
Tráquea y bronquios permeables y de calibre normal. Nódulo en el segmento superior del lóbulo inferior derecho de 2-3 mm, sin variaciones al comparar con examen de Mayo del 2011. No han aparecido otros nódulos. Banda lineal atelectásica subsegmentaria del lóbulo medio y lóbulo inferior derecho. Superficies pleurales normales. Grandes vasos y corazón sin variaciones. La adenopatía paratraqueal superior izquierda descrita en exámenes previos actualmente mide 8 mm (previamente medía 11 mm).

Impresión:
§ Nódulo pulmonar derecho sin variaciones al comparar con estudio previo. § Disminución de tamaño de la adenopatía paratraqueal izquierda.